TC de tórax

Hallazgos:
Árbol tráqueo-bronquial principal permeable. No se observa focos de condensación. Acentuada alteración de arquitectura pulmonar caracterizado por extensas áreas de panalización de predominio basal y periférico, asociado a retículo, algunas bronquiectasias y bronquiolectasias por tracción. Moderado enfisema pulmonar que compromete de ambos vértices, lóbulo medio e inferior derecho. Superficies pleurales y pericardio sin alteraciones. Corazón de tamaño normal. Aorta de trayecto y calibre conservado con calcificaciones parietales. Arteria pulmonar aumentada de calibre mide hasta 36 mm. Calcificaciones coronarias. Adenopatías mediastínicas paratraqueales y subcarinales no confluentes. Esqueleto torácico sin lesiones destructivas. Hernia hiatal por deslizamiento. Espondilosis multisegmentaria.

Impresión diagnóstica:
Enfermedad pulmonar intersticial fibrosa de patrón consistente con UIP, asociado a moderado enfisema. Ateromatosis aórtica y coronaria.